Hallazgos:
Árbol traqueo-bronquial principal permeable. Pulmones adecuadamente insuflados, sin imágenes de condensación. Estabilidad en el tamaño de los nódulos pulmonares respecto a estudio previo: pequeños nódulos sólidos de 4 mm en el segmento posterior del LSD (imagen 128) y segmento lateral del LM (imagen 184); nódulo parcialmente sólido de 6 mm en el segmento basal posterior del LII (imagen 234), y nódulo sólido pericisural izquierdo de 12 mm (imagen 227). Cambios postquirúrgicos del LII. Superficies pleurales sin alteraciones, no se observa derrame pleural ni neumotórax. Corazón de tamaño normal. No se identifica derrame pericárdico. Grandes vasos mediastínicos de calibre y trayecto conservado. Reservorio de quimioterapia en región pectoral derecha con extremo del catéter en vena cava superior. No se identifican linfonodos mediastínicos ni axilares aumentados de tamaño. Esqueleto torácico sin lesiones óseas traumáticas ni infiltrativas evidentes.

Impresión diagnóstica:
Estabilidad en el tamaño de los nódulos pulmonares bilaterales, sin cambios respecto a estudio previo. Resto del examen sin variaciones significativas.